Tomografía computada de tórax

Descripción de hallazgos:
Tráquea permeable. Tubo traqueal con extremo distal en el origen del bronquio fuente derecho. Abundantes secreciones en la carina y bronquios principales, con ocupación casi completa del lumen de los bronquios segmentarios y subsegmentarios los lóbulos inferiores, lo que se acompaña de pequeños focos de relleno alveolar periféricos en los segmentos basales de los lóbulos inferiores. No se observa derrame pleural. Grandes vasos mediastínicos permeables. Algunas calcificaciones parietales aórticas. Catéter doble lumen yugular derecho con extremo distal en aurícula derecha. Corazón de tamaño normal. No se observa derrame pericárdico. Tampoco se observaron adenopatías. Varices adyacentes al esófago distal. Hernia hiatal, pequeño bolsillo de ascitis ascendido al mediastino visceral paraesofágico inferior izquierdo. Ginecomastia bilateral. Sin lesiones óseas de carácter agresivo.

Impresión:
Pequeños focos de relleno alveolar periféricos en los lóbulos inferiores con ocupación bronquial por secreciones, considerar aspiración. Intubación monobronquial derecha. Várices periesofágicas. Hernia hiatal. Ateromatosis aórtica.